INFORME DE TC DE TÓRAX
DESCRIPCIÓN DE HALLAZGOS: Vía aérea principal permeable. No se observa focos de condensación ni nódulos pulmonares. Leve disminución de las opacidades reticulares subpleurales de predominio basal, asociadas a leve vidrio esmerilado. No se observa panalización. No se identifica derrame pleural ni nódulos pleurales. Grandes vasos mediastínicos permeables. Corazón de tamaño normal. No se observa derrame pericárdico. No se identifica adenopatías. Reservorio de quimioterapia subcutáneo pectoral derecho, con extremo distal de catéter en vena cava superior. Esqueleto torácico sin lesiones de tipo infiltrativo. Muy pequeños nódulos hipodensos tiroideos.
IMPRESIÓN DIAGNÓSTICA: Enfermedad pulmonar difusa de patrón indeterminado, con leve disminución. Sin evidencias de diseminación torácica.